Informe de TC de tórax
Descripción de hallazgos: Traquea y vía aérea principal permeables, de calibre normal. Pulmones levemente hipoinsuflados. No se observan focos de condensación pulmonar. Derrame pleural o neumotórax. No se observan nódulos pulmonares. Corazón de tamaño normal. No hay derrame pericárdico. Grandes vasos mediastínicos de trayecto y calibre normal, permeables. No se observan adenopatías mediastínicas.
Impresión diagnóstica: Examen sin evidencias de diseminación pulmonar.